Tomografía computada de tórax

Antecedentes clínicos:
CA de colon etapa IV. Falla renal etapa IV. Se compara con tomografía de febrero de 2016.

Hallazgos:
Tráquea y bronquios permeables. Cambios cicatriciales apicales izquierdos sin cambios significativos. No se observan focos de condensación. Granuloma calcificado en relación a la cisura menor. Han aparecido dos nódulos pulmonares en el lóbulo superior derecho, periféricos en relación al segmento posterior, de 8 y de 5 mm, adyacentes. Bandas atelectásicas basales bilaterales. Tenues imágenes de enfisema centrolobulillar. No se observa derrame pleural. Arteria pulmonar de calibre normal. Dilatación de aorta ascendente, mide 44 mm. Aterosclerosis aórtica y coronaria. Corazón con electrodos en aurícula y VD. No se observan adenopatías hiliares o mediastínicas. Estructura ósea sin lesiones destructivas o infiltrativas.

Impresión:
Nódulos pulmonares periféricos derechos que no estaban presentes en estudio anterior. Enfisema pulmonar. Cambios cicatriciales apicales izquierdos. Dilatación de aorta ascendente. Aterosclerosis aórtica y coronaria.